TOMOGRAFÍA COMPUTADA DE TÓRAX
ANTECEDENTES CLÍNICOS: Evaluar progresión de cáncer. Se cuenta con tomografía de hace 11 días.
HALLAZGOS: Lesión masiforme mediastínica de realce heterogéneo y centro hipodenso, de similar tamaño y características respecto estudio reciente. Mide 63 x 68 x 65 mm en sus diámetros principales. Similar infiltración del miocardio ventricular sin evidenciar categóricamente invasión ni trombos intracavitarios. Se define mejor su extensión por debajo de los grandes vasos mediastínicos, así como su compromiso destructivo hacia la pleura y pared torácica. Las arterias DA y primera diagonal se observan de fino calibre en su recorrido englobadas por la lesión neoplásica. Tronco de la arteria pulmonar y sus ramas segmentarias evaluables sin imágenes que sugieran tromboembolismo. Similar estenosis del tronco izquierdo de la arteria pulmonar y del bronquio fuente y sus ramas segmentarias ipsilaterales ya descritas. Persiste el marcado engrosamiento pleural nodular e irregular hacia el aspecto anterolateral de los tercios medio y superior de la cavidad izquierda. Los otros múltiples implantes pleurales izquierdos que infiltran la pared y destruyen los arcos costales no han variado. No se han agregado nuevas lesiones ni colecciones de gran tamaño adyacentes. Moderado a severo derrame pleural, con signos de loculación hacia el lóbulo superior. Contenido denso laminar en porción declive de la cavidad pleural, posiblemente hemático y leve gas en el espesor del derrame, con un tubo de drenaje pleural instalado en la base. Tráquea y bronquios fuente derecho permeables. La atelectasia pulmonar izquierda muestra discreta mayor insuflación de segmentos del lóbulo inferior izquierdo. Los nódulos subpleurales en lóbulo superior derecho y lóbulo medio, sin cambios. No se observa derrame pleural derecho. Adenopatías mediastínicas paratraqueales, subcarinales subaórticas e hiliares bilaterales de similar tamaño.
IMPRESIÓN DIAGNÓSTICA: Gran masa mediastínica de aspecto neoplásico, con compromiso infiltrativo del miocardio y pericardio, de vasos coronarios y estructuras vasculares y bronquiales hiliares izquierdas, signos compromiso pleural y destrucción de la pared torácica izquierda. Derrame pleural y atelectasia pulmonar izquierda en contexto de compromiso neoplásico pleural, de similar cuantía. Resto sin nuevos hallazgos.